Tomografía computada de tórax

Hallazgos:
Vía aérea central permeable. Pulmones de volumen y arquitectura conservados, presenta una opacidad nodular de relleno alveolar en la periferia del lóbulo superior izquierdo de aproximadamente 13 mm (imagen 260) con opacidades pequeñas, ramificadas en su vecindad que probablemente representan bronquiolitis. Atelectasia pasiva parcial del lóbulo inferior izquierdo. Derrame pleural izquierdo laminar, mínimo derrame pericárdico. Corazón aumentado de tamaño, moderada calcificación de la válvula aórtica. Moderada calcificaciones de arteria coronaria. Calcificación severa del arco aórtico. No se demostró adenopatías hiliares ni mediastínicas. Disminución de altura de algunos cuerpos vertebrales dorsales medios, de aspecto osteoporótico.

Impresión:
Foco de relleno alveolar nodulares en el lóbulo superior izquierdo, probablemente de naturaleza inflamatoria, se sugiere controlar. Leve derrame pleural izquierdo y pericárdico. Ateromatosis cálcica aórtica y coronaria, esclerosis calcificada la válvula aórtica.